TC de tórax
Descripción de hallazgos: Tráquea y bronquios principales permeables. Pulmones adecuadamente insuflados. No se observan focos de condensación. Opacidades reticulares finas de predominio basal y periférico. Patrón en mosaico bi basal que aumenta con la espiración. Nódulos bilaterales menores de 5 mm, en su mayoría calcificados. Pleuras y pericardio normales. Corazón de tamaño normal. El tronco de la arteria pulmonar se encuentra dilatado, mide 33 mm de calibre. Resto de grandes vasos mediastínicos de calibre y trayecto conservado. Ateromatosis de aorta y ramas supraaórticas. Linfonodos mediastínicos de hasta 10 mm en ubicación paratraqueal y subcarinal. No se demostró lesiones infiltrativas o traumáticas evidentes en el esqueleto torácico.
Impresión diagnóstica: Alteración pulmonar intersticial sin elementos de especificidad asociada a atrapamiento aéreo. Signos de hipertensión pulmonar. Nódulos pulmonares bilaterales, de naturaleza indeterminada. Ateromatosis aórtica y de ramas supraaórticas.